TC de tórax
Hallazgos: Árbol traqueo-bronquial principal permeable. Opacidades en vidrio esmerilado de distribución predominantemente periférica, con compromiso de todos los lóbulos pulmonares. Se asocian a pequeños focos de condensación en el segmento apical del LSD, segmento basal posterior del LID y basal lateral del LII. Bandas parenquimatosas subpleurales que predominan en los aspectos posteriores de ambos lóbulos inferiores. Superficies pleurales y pericardio sin alteraciones. Corazón de tamaño normal. Grandes vasos mediastínicos de trayecto y calibre normales. Ateromatosis calcificada de vasos supraaórticos y aorta. Adenopatías paratraqueales, prevasculares y subcarinales de hasta 10 mm de diámetro menor. Esqueleto torácico sin lesiones de aspecto agresivo. En el segmento visible del abdomen se observa cirrosis hepática y esteatosis.
Impresión: Hallazgos altamente sugerentes de neumonía por COVID 19. Ateromatosis aórtica y de vasos supraaórticos. Cirrosis hepática y esteatosis.